Hallazgos: Árbol traqueo-bronquial principal permeable. Pulmones adecuadamente insuflados, con opacidades nodulares en vidrio esmerilado centrolobulillares y peribronquiales bilaterales, con escasas imágenes de árbol en brote. Tenue patrón de atenuación en mosaico en las bases pulmonares que puede estar en contexto de cambios obstructivos de la vía aérea distal. Nódulos paracisurales en el lóbulo superior derecho de 8, 6, 4 y 9 mm (imágenes 92, 121 y 133), que impresionan corresponder a linfonodos. Nódulo de 4 mm en el segmento apical del lóbulo superior derecho (imagen 56) Nódulo pulmonar subpleural de 5 mm en el lóbulo medio. (imagen 174) Superficies pleurales y pericardio sin alteraciones. Corazón de tamaño normal. Grandes vasos mediastínicos de trayecto y calibre normales. Linfonodos mediastínicos e hiliares derechos aumentados de tamaño, de hasta 13 mm de eje menor. Esqueleto torácico sin lesiones traumáticas ni infiltrativas evidentes. Cambios degenerativos de la columna dorsal. Prótesis mamaria izquierda de pared continua.
Impresión: Focos de vidrio esmerilado peribronquial bilateral que sugiere un compromiso infeccioso. Tenue patrón en mosaico que podría estar en contexto de cambios obstructivos de la vía aérea. Linfonodos hiliares y mediastínicos aumentados levemente de tamaño, que podrían ser reactivos. Pequeños nódulos pulmonares inespecíficos. Se sugiere controlar según evolución.